TC de tórax

Hallazgos:
Examen limitado por artefacto de movimiento. Se ha instalado un tubo traqueal que se encuentra a 6.4 cm de la carina. Árbol traqueo bronquial principal permeable. Reexpansión del LM y casi completa del LSD y del LID. Marcada disminución del tamaño de los focos de condensación derechos, persistiendo algunos focos en los segmentos superior del LID y apical y posterior del LSD. Aumento de la extensión de los focos de relleno alveolar y áreas de vidrio esmerilado en el LII y língula. Persiste el engrosamiento septal bilateral liso, mayor que en examen previo. Moderado derrame pleural izquierdo loculado, de leve menor cuantía que en estudio previo, persistiendo un componente hemático a nivel del segmento superior del lóbulo inferior. Catéter multipropósito con extremo distal en receso pleural inferior izquierdo. Significativa disminución de tamaño del neumotórax, actualmente leve, y del derrame pleural derechos. Cambios de pleurodesis parietal derecha. Tubos de drenaje pleural ingresando por la pared costal derecha, con sus extremos distales en las regiones apical y basal posterior derechas. Moderado derrame pericárdico y líquido libre en el mediastino anterior sin cambios significativos. Corazón de tamaño normal, sin variaciones. Válvula protésica tricuspídea. Catéter venoso subclavio izquierdo, con su extremo distal a nivel de la vena braquiocefálica izquierda. Sonda enteral con extremo distal en el antro gástrico. Clips mediastínicos. Suturas de esternotomía bien alineadas y continuas. No se observa lesiones óseas destructivas. Leve aumento del enfisema de partes blandas de la pared torácica a derecha. Clips metálicos en el plano cutáneo en la línea media.

Impresión diagnóstica:
Marcada disminución del hidroneumotórax derecho. Disminución de tamaño de los focos de condensación-atelectasia pulmonares derechos, persistiendo algunos focos de relleno alveolar bilaterales. Derrame pleural moderado a izquierda loculado. Aumento de los signos de edema pulmonar respecto a estudio previo. Derrame pericárdico sin variaciones.